Hallazgos:
Tráquea y bronquios permeables, de calibre conservado. Tenue enfisema centro lobulillar. Tres nódulos sólidos homogéneos, de contornos bien definidos, de 8, 6 y 3 mm. de diámetro, en LID, sin variaciones significativas respecto de examen anterior. No se observan focos de condensación. En las regiones posteriores de ambos pulmones se observa un leve reticulado que persiste en prono sugerente de una enfermedad pulmonar intersticial inicial. No se observa derrame pleural ni neumotórax. Grandes vasos de trayecto y calibre conservado. Corazón de tamaño normal. Pericardio sin alteraciones. Linfonodos hiliares y mediastínicos normales. Fractura de clavícula izquierda estabilizada con placa y tornillo.

Impresión diagnóstica:
Nódulos pulmonares sin variaciones respecto de estudio previo. Enfisema pulmonar.